Informe de TC de tórax
Descripción de hallazgos: Árbol traqueobronquial principal permeable. Imágenes endoluminales en pared lateral derecha de la tráquea y bronquio principal derecho sin cambios. Bronquiectasias en el lóbulo superior derecho y bronquiolectasias por tracción de predominio en los lóbulos inferiores sin cambios. Mínimo enfisema paraseptal. Pulmones adecuadamente insuflados, sin imágenes de condensación. Engrosamiento pleural de distribución subpleural con predominio basal, sin cambios significativos respecto a examen previo. No se observa panal. Pequeñas imágenes nodulares subpleurales y pericisurales, sin cambios. Se observan dos nuevos nódulos en segmentos basales del lóbulo inferior izquierdo (imagen 74) de 6 y 7 mm. Resto de nódulos pulmonares sin cambios. El mayor mide 10 mm (imagen 12), se encuentra en segmento apical del lóbulo superior derecho. No se observa derrame pleural ni pericárdico. Corazón de tamaño normal. Calcificaciones coronarias. Grandes vasos mediastínicos de calibre y trayecto normales. Calcificaciones parietales aórticas. Adenopatías mediastínicas e hiliares sin cambios. Esqueleto sin lesiones traumáticas ni infiltrativas evidentes. Reservorio pectoral izquierdo con catéter con extremo distal en vena braquiocefálica izquierda.
Impresión: Dos nuevos nódulos pulmonares en segmentos basales del lóbulo inferior izquierdo. Resto de nódulos pulmonares bilaterales y adenopatías mediastínicas e hiliares sin cambios significativos. Enfermedad pulmonar intersticial con elementos de fibrosis, sin cambios. Mínimo enfisema pulmonar. Ateromatosis aortocoronaria.